Tomografía computada de tórax

Descripción de hallazgos:
Árbol traqueo-bronquial principal permeable. Imágenes de impactación mucosa de la vía aérea en lóbulos superiores. Nódulo sólido pericisural del segmento anterior del lóbulo derecho de 7 mm (Serie 2, Imagen 181), con aspecto de linfonodo pulmonar y sin cambios respecto a estudio previo. Otro pequeño nódulo calcificado del segmento lateral del lóbulo medio de 2 mm (Serie 2, Imagen 163), benigno. Superficies pleurales y pericardio sin alteraciones. Corazón tamaño normal. Grandes vasos mediastínicos de trayecto y calibre normal. Arterias bronquiales levemente dilatadas, miden menos de 3 mm. Linfonodos mediastínicos de tamaño normal. Esqueleto torácico sin lesiones infiltrativas evidentes. Fracturas antiguas de los arcos posteriores de las 9na y 10ma costillas izquierdas. Cambios degenerativos de la columna dorsal. Reservorio de quimioterapia en región pectoral derecha, con extremo distal en unión cavo atrial. Pequeño nódulo hipodenso tiroideo izquierdo. Esófago-entero anastomosis amplia, sin adenopatías adyacentes.

Impresión diagnóstica:
Examen sin evidencia de diseminación torácica del primario conocido. Resto del estudio sin cambios.